Hallazgos: Tráquea y bronquios principales permeables. Nódulos no calcificados en el parénquima pulmonar, uno en el segmento ápico-posterior del lóbulo superior izquierdo de 2 mm y otro en el segmento lateral del lóbulo medio de 4 mm, ambos ya presentes en el estudio previo, sin variaciones. Hay un nódulo de 2 mm en el segmento basal posterior del lóbulo inferior derecho, no evidente en las imágenes disponibles del estudio previo, lo que eventualmente pudiera deberse a parámetros técnicos (menor espesor de corte de estudio actual). No observo signos de enfermedad pulmonar intersticial ni áreas de condensación. En mediastino no se observa adenopatías, estructuras vasculares mediastínicas de calibre normal. Reservorio de quimioterapia en pared torácica superior izquierdo, catéter con su extremo distal a nivel de la vena cava superior. Remanente tímico de aspecto normal para la edad. Corazón de tamaño normal, no se observa alteraciones pericárdicas.
Impresión: Control de sarcoma de Ewing, dos pequeños nódulos pulmonares estables. Diminuto nódulo pulmonar del lóbulo inferior derecho no evidente en el estudio previo, probablemente por factores técnicos.